Tomografía computada de tórax
Descripción de hallazgos: Tráquea y bronquios principales permeables. Condensación en ambos lóbulos inferiores asociado a disminución de volumen. Derrame pleural bilateral, mayor a izquierda. Al comparar con examen previo ha aumentado levemente el derrame pleural en el lado izquierdo. No se observan otros cambios. Tubo traqueal bien situado. Vía venosa con extremo en vena cava superior. Corazón de tamaño normal. No se observa linfonodos mediastínicos aumentados de tamaño.